Hallazgos:
Vía aérea principal permeable. Engrosamiento leve difuso de la pared bronquial. Foco de condensación que compromete principalmente el segmento basal anteromedial del lóbulo inferior izquierdo, que presenta una cavitación de aproximadamente 33 mm, abomba la cisura mayor hacia anterior y se acompaña de vidrio esmerilado periférico y pequeños otros focos de relleno alveolar y en vidrio esmerilado principalmente centrolobulillares en los demás segmentos del lóbulo inferior izquierdo, así como en la língula. Líquido pleural laminar izquierdo. No se observa derrame pericárdico. Grandes vasos mediastínicos permeables y de calibre normal. Corazón de tamaño normal. No se observan linfonodos mediastínicos mayores de 10 mm, algunos linfonodos hiliares izquierdos levemente aumentados de tamaño hasta 8 mm. Sin lesiones óseas de carácter destructivo.

Impresión:
Neumonía cavitada del lóbulo inferior izquierdo y focos de relleno alveolar y vidrio esmerilado en el pulmón izquierdo, de aspecto inflamatorio - infeccioso. Pequeñas adenopatías hiliares izquierdas.